Hallazgos: Examen técnicamente adecuado, arteria pulmonary y segmentarias bien opacificadas. No se observan defectos de llene sugerentes de trombos. Arteria pulmonar aumentada de calibre, mide 33 mm con signos de reflujo del medio de contraste hacia el sistema venoso. Arteria pulmonar a nivel de la bifurcación de calibre normal. Aumento de tamaño de la aurícula izquierda, mide 53 mm. Ventrículos de tamaño conservado con índice VD/VI normal. Placas de ateroma calcificadas aorticas y coronarias. Vía aérea principal permeable. No se observan focos de condensación. Engrosamiento del intersticio axial, periférico y cisural bilateral. Moderado derrame pleural bilateral. No se observa neumotórax. No se observa linfonodos mediastínicos aumentados de tamaño. Marcado aumento de tamaño difuso de la glándula tiroides. En relacion a la region mamaria izquierda se observan a lo menos dos lesiones polilobuladas de hasta 55 mm, ambas calcificadas en su periferia.
Impresión: Examen sin evidencia de tromboembolismo pulmonar. Cardiomegalia. Signos sugerentes de hipertensión pulmonar. Signos de edema pulmonar intersticial asociado a derrame pleural. Ateromatosis aortica y coronaria. Bocio difuso. Nódulos mamarios izquierdos calcificados que pueden corresponder a focos de necrosis grasa.